Tomografía computada de tórax

Hallazgos:
Árbol traqueo-bronquial principal permeable. Se mantienen los focos de condensación en todos los lóbulos el pulmón derecho y en lóbulo superior izquierdo. El enfisema paraseptal y centrilobular bilateral se mantienen sin cambios al igual que la atelectasia pasiva del lóbulo inferior derecho. Discreto aumento del derrame pleural derecho, manteniéndose los signos de loculación. Leve neumotórax derecho. Se ha instalado un drenaje pleural, con extremo distal en los segmentos basales del lóbulo inferior derecho. Corazón de tamaño normal, con calcificaciones en el plano valvular aórtico. Se mantiene de similares características el derrame pericárdico. Grandes vasos mediastínicos de trayecto y calibre normales. Ateromatosis cálcica del arco aórtico y vasos supraaórticos. Adenopatías paratraqueales inferiores, prevasculares y pericardiofrénicas de hasta 11 mm. Esqueleto torácico sin evidencia de lesiones de aspecto agresivo. Lesiones focales hepáticas hipodensas tabicadas, que presentan realce periférico, la mayor de ellas en el segmento VIII mide 77 mm. Dilatación segmentaria de la vía biliar en el lóbulo hepático izquierdo. Falta de representación de la vena porta izquierda.

Impresión diagnóstica:
Focos de condensación, en todos los lóbulos del pulmón derecho y lóbulo superior izquierdo. Leve aumento del derrame pleural derecho, con signos de loculación. Leve neumotórax derecho. Lesiones focales hepáticas compatibles con abscesos. Dilatación segmentaria de la vía biliar intrahepática de lóbulo hepático izquierdo. Falta representación de la vena porta izquierda. Adenopatías paratraqueales inferiores, prevasculares y pericardio frénicas. El resto del estudio no presenta alteraciones significativas.